TOMOGRAFÍA COMPUTADA DE TÓRAX

HALLAZGOS:
Árbol tráqueo-bronquial principal permeable. Grandes vasos mediastínicos de trayecto y calibre normal. Ascenso diafragmático derecho. Pulmones bien insuflados, sin sombras de condensación ni evidencias radiológicas de enfisema. Quiste pulmonar de 7 mm en segmento apical del lóbulo superior derecho. Se observan los siguientes nódulos pulmonares: 1. Nódulo de 3 mm en segmento basal posterior del lóbulo inferior izquierdo. 2. Nódulo de 2 mm en segmento basal lateral del lóbulo inferior izquierdo. 3. Nódulo de 3 mm en segmento basal posterior del lóbulo inferior derecho. 4. Nódulo de 2 mm en segmento basal posterior del lóbulo inferior derecho. 5. Nódulo subpleural de 2 mm en segmento apicoposterior del lóbulo superior izquierdo. 6. Nódulo de 2 mm en segmento apicoposterior del lóbulo superior izquierdo. 7. Nódulo de 4 mm en segmento superior del lóbulo inferior izquierdo. 8. Nódulo de 3 mm en segmento lateral del lóbulo medio derecho. No se observa derrame pleural. No se observa linfonodos mediastínicos aumentados de tamaño. Corazón de tamaño normal. Esqueleto torácico sin alteraciones

IMPRESIÓN DIAGNÓSTICA:
Nódulos pulmonares de naturaleza indeterminada.